Tomografía computada de tórax
Descripción de hallazgos: Artefacto por movimiento respiratorio, que disminuye la calidad de imagen. Vía aérea principal permeable. No se observa focos de condensación. Bandas atelectásicas y nódulo calcificado en el segmento apicoposterior de lóbulo superior izquierdo, de aspecto secuelar. Los pequeños nódulos pulmonares descritos en examen de mayo de 2018 no son comparables debido al artefacto en los lóbulos inferiores, pero no se observa nódulos pulmonares de morfología sospechosa. Tampoco se identifica derrame pleural. Grandes vasos mediastínicos permeables. Calcificaciones parietales aórticas y coronarias. Corazón de tamaño normal. No se observa derrame pericárdico. Contenido líquido en el lumen del esófago. No se observa adenopatías. Ascenso del hemidiafragma derecho. Reservorio de quimioterapia subclavicular derecho, con extremo de catéter en vena cava superior. No se observa lesiones óseas infiltrativas.
Impresión diagnóstica: Ateromatosis aortocoronaria.